Tomografía computada de tórax
Hallazgos: Tráquea y bronquios principales permeables. Engrosamiento bronquial difuso y algunos tapones mucosos bronquiales subsegmentarios bilaterales. Pequeñas bronquiectasias cilíndricas bilaterales mayor en ambas bases. Se ha resuelto el compromiso parenquimatoso alveolar pulmonar bilateral. Persiste el leve retículo periférico subpleural en ambos lóbulos superiores e inferiores, de similar cuantía y distribución respecto del control de marzo de 2016. Cambios postquirúrgicos en lóbulo inferior derecho. Persisten sin cambios significativos los nódulos de 4 mm en el lóbulo superior derecho (imagen 48) y de 5 mm en segmento basal posterior del lóbulo inferior derecho de 5 mm (imagen 163). No se han agregado nuevas lesiones nodulares pulmonares de aspecto sospechoso. No se observa derrame pleural ni pericárdico. Corazón de tamaño normal. Calcificaciones en vasos coronarios. Grandes vasos actínicos de calibre conservado. Placas calcificadas aórticas y en troncos vasculares supraaórticos. No se identifican adenopatías en mediastino. Esqueleto torácico sin lesiones destructivas evidentes. Pequeñas calcificaciones en el plano glandular de la mama izquierda. Resto sin variación.
Impresión: Resolución del compromiso parenquimatoso alveolar pulmonar bilateral visible en estudio de junio de 2016. Opacidades reticulares subpleurales en contexto de patología de base, que no han varíado significativamente al comparar con estudio de marzo de 2016. Bronquiectasias bilaterales y cambios de aspecto inflamatorio de la vía aérea. Nódulos pulmonares derechos estables respecto a controles del 2016, benignos. Ateromatosis aortocoronaria y de vasos supraaórticos.